HALLAZGOS:
Árbol traqueobronquial principal permeable. Bronquiectasia aislada en el segmento apical del lóbulo superior derecho. Leve engrosamiento difuso de las paredes bronquiales. Enfisema centroacinar y paraseptal leve. No se observan nódulos pulmonares ni focos de condensación. Pequeñas imágenes bilaterales de retracción pleural de distribución superior y posterior, inespecíficas. Pericardio sin alteraciones. Corazón de tamaño normal. Grandes vasos mediastínicos de trayecto y calibre conservado. Placas calcificadas en arterias coronarias, aorta y vasos supraórticos. No se observa adenonopatías mediastínicas. Esqueleto torácico sin lesiones de aspecto infiltrativo. Cambios osteodegenerativos en columna dorsal. Hernias diafragmáticas posteriores con contenido adiposo, sin signos de complicación.

IMPRESIÓN:
Sin evidencias de diseminación en el tórax. Enfisema pulmonar. Ateromatosis aortocoronaria y de vasos supraórticos.